HALLAZGOS: Examen con artefacto de movimiento, especialmente en la raiz aórtica, lo que limita su evaluación. Situs solitus atrial, bronquial y visceral. Retornos venosos pulmonares y sistémicos normales. Concordancia atrioventricular. Discordancia ventriculoarterial (transposición) operada. Se observan cambios propios de una cirugía de switch arterial. CIV. Residual. Dilatación de cavidades izquierdas. Dilatación de la aorta raíz aórtica hasta 53 mm en este estudio no gatillado. Aorta ascendente en la porción tubular y aorta descendente normal. Vasos supraaorticos de calibre y trayecto normal. Árbol tráqueo-bronquial principal permeable. Pulmones bien insuflados, sin imágenes de condensación ni nódulos sospechosos. No se observa derrame pleural. No se observa linfonodos mediastínicos aumentados de tamaño. Corazón aumentado de tamaño a expensas de cámaras cardiacas izquierdas. Pectus carinatum.
IMPRESIÓN: Transposición de los grandes vasos operada. Cardiomegalia a expensas de cavidades izquierdas. CIV residual. Dilatación de la raíz aórtica.